INFORME DE TC DE TÓRAX
DESCRIPCIÓN DE HALLAZGOS: Traquea y bronquios permeables, sin variaciones significativas al comparar con estudio anterior. En la mitad superior de ambos pulmones, persiste el aumento de densidad en vidrio esmerilado y patrón reticular sin variaciones significativas. Ya no se observa el tubo de drenaje pleural que se encontraba instalado en la cavidad pleural derecha. En la mitad inferior de ambos pulmones han disminuido los focos de condensación visualizados que se observaban en estudio previo y que comprometían principalmente las regiones posteriores, persistiendo el patrón reticular y bronquiectasias por tracción secundaria a enfermedad intersticial. Ha disminuido también el derrame pleural el cual es leve en este control a derecha. Grandes vasos de configuración y calibre conservado. Corazón sin cambios de tamaño. Vía venosa con extremo en vena cava superior. No se observa linfonodos hiliares o mediastínicos aumentados de tamaño. Sonda enteral avanzada hacia el abdomen.